TC de tórax
Hallazgos: Tráquea y bronquios permeables, de calibre conservado. En el lóbulo inferior izquierdo persiste nódulo de 4 mm sin cambios. No se observa derrame pleural. Corazón y grandes vasos sin variaciones. No se observan linfonodos hiliares o mediastínicos aumentados de tamaño. No se observan lesiones óseas.
Impresión: Nódulo pulmonar izquierdo estable.